Informe de TC de tórax
Hallazgos: Examen técnicamente adecuado, con buena opacificación de la arteria pulmonar y sus ramas. Defectos de llene central en rama segmentaria basal posterior derecha, el cual distiende el vaso, compatible con trombo agudo. Tronco de la arteria pulmonar de 38 mm de diámetro, sin cambios respecto a estudio previo. Cámaras cardiacas de tamaño aumentado en forma global, con relación VD/VI < 1. Grandes vasos mediastínicos sin alteraciones. Ateromatosis aorto coronaria. No se observan linfonodos mediastínicos aumentados de tamaño. Superficies pleurales y pericardio sin alteraciones. Árbol traqueo-bronquial principal permeable. Presencia de tubo traqueal bien situado, a aproximadamente 40 mm de la carina. Sonda enteral en esófago, con su extremo distal en cámara gástrica. Pulmones adecuadamente insuflados, con presencia de retículo intralobulillar, bronquiectasias, bronquiolectasias por tracción y panalización, de distribución prediminantemente periférica y con gradiente apico-basal. Existen además áreas de atrapamiento aéreo bibasales y engrosamiento de la vía aérea periferica, sin cambios significativos respecto a estudio previo. Artrodesis de T11 A L3 con barras y tornillos de fijación posterior.
Impresión: Compatible con tromboembolismo agudo de ramas segmentarias basales derechas, sin signos de sobrecarga de cámaras derechas, al comparar con exámenes previos. Enfermedad pulmonar difusa fibrosante, consistente con UIP, sin cambios significativos. Hallazgos de enfermedad de vía aérea pequeña Cardiomegalia. Ateromatosis aorto coronaria.